TC de tórax

Descripción de hallazgos:
Reservorio en pared torácica superior izquierda con extremo distal del catéter a nivel de la vena cava superior. Escasa representación del tronco venoso izquierdo compatible con trombosis crónica. Vena yugular izquierda de pequeño calibre probablemente este mismo contexto. No observo cambios significativos respecto control previo.En el mediastino el corazón y los grandes vasos son de calibre y trayecto normal, hay calcificación coronaria. Derrame pericárdico laminar hacía anterior. No hay derrame pleural. Tráquea, vía aérea central de calibre normales sin lesiones. Parénquima pulmonar de volumen y arquitectura normal, sin nódulos o masas que sugieran presencia de implantes secundarios. En el esqueleto torácico no se demostró lesiones destructivas.

Impresión diagnóstica:
Sin evidencia de diseminación torácica.